Tomografía computada de tórax

Hallazgos:
Examen técnicamente adecuado, con buena opacificación de la arteria pulmonar y sus ramas. No se observan defectos de llene en el árbol arterial pulmonar compatibles con trombos. Tronco de la arteria pulmonar de 26 mm de diámetro. Cámaras cardiacas de tamaño conservado, con relación VD/VI < 1. Grandes vasos mediastínicos sin alteraciones. Aorta elongada con extensa ateromatosis del arco aórtico, aorta descendente, de los vasos supraaórticos y de arterias coronarias. No se observan linfonodos mediastínicos aumentados de tamaño. Superficies pleurales y pericardio sin alteraciones. Árbol traqueo-bronquial principal permeable. No se observa imágenes de condensación, nódulo calcificado en segmento apical del lóbulo superior derecho, de 5 mm, benigno. No se observan nódulos sospechosos. Bandas atelectásicas subsegmentarias bibasales y lingulares. Esqueleto torácico sin lesiones de aspecto agresivo. Espondilosis dorsolumbar.

Impresión:
Examen sin evidencias de tromboembolismo pulmonar. Extensa ateromatosis aórtica, de los vasos supraaórticos y de las arterias coronarias.